Descripción de hallazgos:
Examen técnicamente adecuado, con buena opacificación de la arteria pulmonar y sus ramas segmentarias. No se observan defectos de llene sugerentes de trombos. Tronco de la arteria pulmonar de calibre normal, mide 28 mm a nivel de la bifurcación. Cámaras cardiacas de tamaño normal, sin desviación de septo y con relación VD/VI menor a 1. Grandes vasos mediastínicos de trayecto y calibre normales. Placas ateromatosas calcificadas en el arco aórtico y vasos supraaórticos. Se ha retirado el catéter venoso subclavio derecho y se ha instalado un catéter venoso izquierdo con el extremo distal en la unión cavo atrial. Superficies pleurales y pericardio sin alteraciones. Leve derrame pleural bilateral, de similar cuantía. No se observa linfonodos mediastínicos aumentados de tamaño. Árbol tráqueo-bronquial principal permeable, con escasas secreciones traqueales. Tubo traqueal con el extremo distal a 43 mm de la carina. Disminución de densidad de las condensaciones bilaterales descritas en el estudio previo, manteniendo similar extensión, siendo actualmente más marcadas en la língula y lóbulo medio. La dilatación bronquial asociada persiste de similar magnitud. Enfisema paraseptal libre y trazas enfisema centrilobulillar, sin cambios. Esqueleto torácico sin lesiones de aspecto agresivo. Sonda enteral cursando por el esófago, con extremo distal en situación infradiafragmática.

Impresión:
Examen sin evidencias para tromboembolismo pulmonar. Compromiso pulmonar bilateral condensante, de menor densidad y similar extensión. Resto del estudio sin cambios significativos.